TC DE TÓRAX

HALLAZGOS:
Traquea y árbol bronquial principal permeables. Pulmones adecuadamente insuflados. No observo imágenes de condensación. Nódulos pulmonar de 3 mm en el segmento posterior del lóbulo superior derecho. Nodulo de 4 mm en el segmento basal anterior derecho. Nódulo de 2 mm en el segmento anterior del lóbulo superior izquierdo. No se observa derrame pleural ni neumotórax. No se observan linfonodos mediastínicos aumentados de tamaño. Corazón de tamaño normal Grandes vasos de trayecto normal, con dilatación de la aorta ascendente hasta 4 cms. En la porción más lateral y superior de la mama izquierda se observa una imagen nodular densa de 29 x 25 mm.

IMPRESIÓN:
Dilatación de aorta ascendente. Pequeños nódulos pulmonares de carácter de naturaleza indeterminada.